INFORME DE TC DE TÓRAX
DESCRIPCIÓN DE HALLAZGOS: Árbol traqueo-bronquial principal permeable. No se observa nódulos pulmonares de aspecto sospechoso. Pequeño nódulo de 3 mm en el segmento apical del lóbulo superior derecho (54). Opacidades nodulares centrolobulillares en vidrio esmerilado, algunas con morfología en "árbol en brote" en segmento anterior del lóbulo superior derecho y, en menor medida, en los segmentos posterior del lóbulo superior derecho y superior del lóbulo inferior derecho, asociadas a engrosamiento bronquial. No se observa focos de condensación. Pleura y pericardio sin alteraciones. Grandes vasos mediastínicos de calibre normal. Mínima dilatación de arterias bronquiales desde la aorta descendente, hasta 2 mm. Corazón de tamaño normal. No se identifican linfonodos mediastínicos aumentado de tamaño. Linfonodos calcificados axilares izquierdos. No se identifica lesiones óseas de aspecto agresivo.
IMPRESIÓN DIAGNÓSTICA: Signos de bronquiolitis infecciosa derecha.